TC de tórax

Descripción de hallazgos:
Árbol traqueo-bronquial principal permeable. Bronquiectasias cilíndricas bilaterales. Engrosamiento de las paredes bronquiales e impactación mucosa en vía aérea periférica, mayor en língula, lóbulo medio y lóbulos inferiores. Han regresado las opacidades en vidrio esmerilado de los lóbulos superiores, vistas en estudio previo. Focos de relleno alveolar que comprometen los lóbulos inferiores y el lóbulo medio. Muy tenues opacidades en vidrio esmerilado en lóbulos superiores. Leve derrame pleural bilateral, mayor a derecha. Corazón de tamaño normal. Moderado derrame pericárdico. Grandes vasos mediastínicos de trayecto y calibre normales. Ateromatosis calcificada de aorta, arterias coronarias y troncos supraaórticos. Linfonodos mediastínicos aumentados de tamaño paratraqueales superiores, inferiores, subaórticos y subcarinales de hasta 17 mm, que han disminuido de tamaño respecto a examen previo. Esqueleto torácico sin lesiones traumáticas ni infiltrativas evidentes. Incurvación escoliótica de columna dorsolumbar de convexidad izquierda. Tiroides heterogénea, con pequeñas calcificaciones.

Impresión diagnóstica:
Focos de relleno alveolar bilaterales que pueden estar en contexto inflamatorio-infeccioso. Leve derrame pleural bilateral. Moderado derrame pericárdico. Adenopatías mediastínicas. Bronquiectasias bilaterales. Ateromatosis aortocoronaria y de troncos supraaórticos.